Hallazgos: Árbol tráqueo-bronquial principal permeable. Grandes vasos mediastínicos de trayecto y calibre normal. Pulmones bien insuflados, sin imágenes de condensación. Nódulo sólido de 6 mm en el segmento basal posterior derecho. Opacidad nodular mal delimitada, con componente sólido y subsólido en el lóbulo inferior izquierdo segmento posterior, de aproximadamente 4 mm., que corresponde a nódulo descrito en estudio previo. No se observa derrame pleural. Adenopatías mediastínicas paracardiacas. Corazón de tamaño normal. Masa con densidad de partes blandas, polilobulada y bien delimitada, en la región prevascular, mide 4 x 1,8 cm.
Impresión: Masa mediastínica anterior, plantea timoma como primera posibilidad. Nódulo sólido basal derecho de naturaleza indeterminada. Nódulo mixto basal izquierdo sospechoso.